Tomografía computada de tórax

Hallazgos:
Árbol tráqueo-bronquial principal permeable, con algunas imágenes de impactación mucosa.Tubo orotraqueal a 32 mm de la carina. Moderado neumotorax a derecha y leve a izquierda, asociado a extenso enfisema subcutáneo cervicotorácico y leve neumomediastino. Presenta dos tubos de drenaje pleural derechos con extremo distal hacia el tercio superior del hemitorax, en posición anterior y posterior respectivamente. El drenaje pleural izquierdo inferior cursa un trayecto adyacente al mediastino y el superior presenta su extremo distal hacia posterior, observandose mínimo neumotorax ipsilateral. Extenso compromiso enfisematoso del parenquima pulmonar, con predominio de bulas apicales bilaterales, la mayor de 51 mm a derecha. Imágenes de condensación basales y posteriores con agrupamiento de estructuras broncovasculares, determinadas por hipoventilación y atelectasia de ambos lóbulos inferiores. Grandes vasos mediastínicos de trayecto y calibre normal. Aorta torácica con placas de ateroma calcificadas a lo largo de su trayecto, afectando también vasos supraaórticas y coronarios. Sonda enteral avanzada a abdomen. Asas de alambre de estereotomía continuas. Clips quirúrgicos en línea media. Esternotomia no consolidada, no desplazada. Corazón aumentado de tamaño. Válvula protésica aórtica y recambio aorta ascendente, Electrodos epicárdicos. Hematoma retroaortico de 2 cm. Leve derrame pericárdico. Leve derrame pleural. No se observa linfonodos mediastínicos aumentados de tamaño.

Impresión:
Enfisema buloso. Neumotórax leve a izquierda y moderado a derecha, asociado a enfisema subcutáneo cervicotorácico y leve neumomediastino. Atelectasias bibasales. Leve derrame pericárdico. Ateromatosis aórtica. Hematoma retroaortico.